TC de tórax

Descripción de hallazgos:
Árbol tráqueo-bronquial principal permeable. Masa mediastínica anterior y superior izquierda de aproximadamente 9 x 8 x 9.5 cm con extensión parcial hacia mediastino media. Realza de forma heterogénea y presenta calcificaciones centrales. Contacta ampliamente con la aorta y el tronco de arteria pulmonar, englobando la rama pulmonar izquierda con importante estenosis de esta. No se visualiza arteria pulmonar para el LSI. Linfonodos mediastinico prevascular y paratraqueal inferior derecho discretamente aumentados de tamaño. Pulmones bien insuflados, sin imágenes de condensación ni nódulos Opacidades bibasales de carácter hipoventilatorio. No se observa derrame pleural.Corazón de tamaño normal. Aorta de calibre normal. Arteria subclavia derecha aberrante.

Impresión diagnóstica:
Masa mediastínica anterior de aspecto neoplásico con adenopatías regionales, posiblemente de origen tímico. La presencia de calcificaciones y el escaso compromiso de otros grupos ganglionares, hace menos probable un desorden linfoproliferativo.